TC de tórax

Descripción de hallazgos:
Árbol traqueo-bronquial principal permeable. Traqueocele de 13 mm en el aspecto posterolateral derecho. No se identifican imágenes de condensación ni nódulos pulmonares sospechosos. Pequeños granulomas calcificados bilaterales. Vidrio esmerilado basal posterior bilateral y bandas parenquimatosas, de aspecto atelectásico. Pericardio sin alteraciones. Leve derrame pleural bilateral, laminar a derecha. Grandes vasos actínicos de calibre y trayecto conservados. Pequeñas placas ateromatosas calcificadas aórticas y en algunos vasos supraaórticos. Corazón de tamaño normal. No se observan linfonodos mediastínicos, hiliares ni axilares mayores de 10 mm. Algunos linfonodos epipericárdicos de hasta 4 mm y uno prevascular de hasta 7 mm. Esqueleto torácico sin lesiones infiltrativas evidentes. Reservorio quimioterapia región pectoral derecha, con extremo distal del catéter en vena cava superior.

Impresión:
Leve derrame pleural bilateral. Ateromatosis aórtica y de vasos supraaórticos.